Informe de TC de tórax

Hallazgos:
Buena opacificación de arteria pulmonar, no identificando defectos de llene en el árbol arterial pulmonar que sugieran trombos. Tronco de la arteria pulmonar de 28 mm de diámetro. Cámaras cardiacas de tamaño conservado, con relación VD/VI < 1. Defecto de lleno de la aurícula izquierda, de aproximadamente 30 x 36 mm, con presencia de artefactos de flujo. Grandes vasos mediastínicos sin alteraciones. No se observan linfonodos mediastínicos aumentados de tamaño. Derrame pleural bilateral, de similar cuantía que en examen de de 16 de febrero. Árbol traqueo-bronquial principal permeable. Pulmones sin imágenes de condensación ni nódulos. Persiste engrosamiento septal liso bilateral, de mayor cuantía en estudio previos. Esqueleto torácico sin lesiones destructivas ni infiltrativas evidentes.

Impresión diagnóstica:
Defecto de lleno de la aurícula izquierda que puede corresponder a un mixoma auricular descrito como antecedente. Signos congestivos pulmonares de mayor cuantía en estudio previo. Resto del examen sin cambios.